Tomografía computada de tórax
Descripción de hallazgos: Árbol tráqueo-bronquial principal permeable. Vasos mediastínicos de trayecto normal. Aorta ascendente de 34mm, tronco arteria pulmonar de 34mm, aorta descendente hasta 39mm de diámetro con ateromatosis cálcica de su pared. El calibre del lumen aortico es irregular, sin demostrar aneurismas propiamente tal. Pulmones sin imágenes de condensación ni nódulos. Bandas atelectásicas lingulares y bibasales. Derrame pleural laminar izquierdo, asociado a algunas placas de engrosamiento pleural lineal a posterior y cisural. No se observa linfonodos mediastínicos aumentados de tamaño. Corazón aumentado de tamaño. leve derrame pericárdico. Tiroides nodular, aumentada de tamaño con extensión intratoráxica.
Impresión: Dilatación leve tronco arteria pulmonar. Ateromatosis del arco y aorta descendente. Cardiomegalia Bocio.